TC DE TÓRAX

DESCRIPCIÓN DE HALLAZGOS:
Se obtuvo moderado realce en el territorio arteria pulmonar con la inyección de contraste endovenoso. El tronco de la arteria pulmonar presenta un calibre en límites normales (25 mm.). No se encontró defectos de llene hasta el nivel subsegmentario. Focos de condensación que comprometen a ambos lóbulos inferiores con broncograma aéreo. Derrame pleural bilateral de leve cuantía. No observo neumotórax ni neumomediastino, tubo traqueal bien posicionado. Vía aérea central permeable. Corazón de tamaño normal. Sonda enteral por esófago torácico con extremo distal dirigido al abdomen. Vía venosa central yugular derecha con extremo distal de catéter en tronco venoso derecho.

IMPRESIÓN:
Sin evidencias de tromboembolismo pulmonar. Condensación bilobar. Derrame pleural de leve cuantía.